Tomografía computada de tórax

Hallazgos:
Se obtuvo opacificación adecuada del territorio arterial pulmonar, pero hay extensos artefactos de movimiento que hacen el estudio no - diagnóstico desde el nivel segmentario en los lóbulos inferiores. En estas condiciones: El tronco de la arteria pulmonar se ve de calibre normal (2,6 cm) y se encuentra permeable al igual que las ramas principales y lobares intra pulmonares. No se encontró imágenes categóricas de defectos de llene. En el parénquima pulmonar hay atelectasia de aspecto pasiva en ambos lóbulos inferiores, que ha derecha se asocia a un foco periférico de condensación con una pequeña cavitación central de segmentos basal posterior, y engrosamiento de los bronquios regionales. Nódulo de 5 mm en el segmento apical del lóbulo superior derecho. Mínimo enfisema pulmonar. Aorta torácica de calibre normal, sin evidencias de disección. Corazón de tamaño norma. Derrame pericárdico laminar. Esófago torácico de características normales. En los cortes abdominales se observa un Granuloma calcificado hepático y edema peri renal bilateral. Traquea y bronquios principales permeables, contenido mucoso ocupando el lumen de bronquios segmentarios en el lóbulo inferior derecho.

Impresión:
Examen con limitaciones técnicas, sin evidencias de tromboembolismo pulmonar. Nódulo pulmonar. Leve enfisema. Foco de condensación con una pequeña cavitación en su interior basal posterior derecho ¿aspiración?. Impactación mucosa en bronquios segmentarios del lóbulo inferior derecho. Edema peri renal. Ateromatosis coronaria.